Informe de TC de tórax
Descripción de hallazgos: Vía aérea principal permeable. Extenso derrame pleural izquierdo, con densidad de agua, determina atelectasia casi completa del pulmón izquierdo y desplazamiento del mediastino hacia la derecha, sin cambios significativo. Los vasos pulmonares izquierdos están disminuidos de calibre, especialmente las venas pulmonares izquierdas, filiformes. Moderado derrame pleural derecho, con densidad de agua y sin signos de complicación, sin cambios. Porciones visibles del parénquima pulmonar derecho, sin alteraciones. Corazón de tamaño normal. No se observa derrame pericárdico. Tronco arterial pulmonar de calibre normal. Aorta torácica de calibre normal. Adenopatías paracardíacas izquierdas, paratraqueales superiores e inferiores derechas, axilares y subcarinales de hasta 14 mm. Esqueleto torácico sin lesiones infiltrativas. Fusión de parte quinto arco costales posteriores izquierdos. Gran masa sólida hipovascular retroperitoneal sin cambios. Ascitis.
Impresión: Extenso derrame pleural izquierdo y moderado a derecha, posiblemente secundario, sin cambios significativos con respecto estudio previo. Masa retroperitoneal de aspecto neoplásico. Adenopatías mediastínicas.